HALLAZGOS: Examen técnicamente correcto, con adecuada opacificación del tronco pulmonar. Persiste sin cambios el defecto de llene central de la arteria subsegmentaria basal posterior derecha compatible con trombo, no se identifica nuevos defectos de llene del árbol arterial pulmonar. Tronco arterial pulmonar mide 24 mm. Corazón de tamaño normal. Relación VD/VI <1. Tráquea y bronquios principales permeables. Resolución casi completa del foco de condensación periférico del LID, persistiendo solo una fina banda de aspecto cicatricial. No se observa nódulos pulmonares mayores a 4mm.
IMPRESIÓN: Persistencia del defecto de llene de arteria subsegmentaria. Resolución del foco de condensación.